Tomografía computada de tórax
Descripción de hallazgos: Múltiples lesiones líticas en cuerpos vertebrales y costales con masa de partes blandas que infiltra muro posterior y pediculo de T8 y que compromete el agujero de conjunción a este nivel. Fractura del arco posterior derecho de C7 Árbol tráqueo-bronquial principal permeable. Aorta ascendente mide 31 mm, la descendente 29. El tronco de la arteria pulmonar mide 31 mm. Con calcificaciones parietales de la aorta torácica y arterias coronarias. Relación VD/VI mayor a 1 Bandas atelectasicas bibasales. Nódulos calcificados de 3 mm en segmento superior del LSD y lateral del LII. No se observa derrame pleural. No se observa linfonodos mediastínicos aumentados de tamaño. Corazón de tamaño normal.
Impresión: Multiples lesiones liticas de cuerpos vertebrales dorsales y costales sugerentes de compromiso secundario. Signos de hipertension pulmonar y sobrecarga ventricular derecha.